Informe de TC de tórax

Descripción de hallazgos:
Tráquea y bronquios principales permeables. Pulmones bien insuflados, sin imágenes de condensación. Nódulo de 4 mm en el segmento basal lateral del lóbulo inferior izquierdo. Nódulo adosado de 4 mm en el segmento a nivel del lóbulo medio. No observo áreas de consolidación del parénquima pulmonar. En ventana ósea no se observa evidencia de fractura desplazada, existe una angulación localizada del 4° arco costal anterior derecho, que puede corresponder a una fractura incompleta. No se observa derrame pleural ni pericárdico. Corazón y los vasos del mediastino son de calibre normal, mediastino libre de adenopatías.

Impresión:
Pequeños nódulos pulmonares de aspecto indeterminado. Aspecto de una pequeña fractura incompleta costal anterior.